TC de tórax

Hallazgos:
Las opacidades pulmonares nodulares en vidrio esmerilado visualizadas en estudio anterior han disminuido de densidad y algunas de tamaño. No se han agregado otras alteraciones en el parénquima pulmonar. No se observa derrame pleural. Banda atelectásica subsegmentaria en la língula y el lóbulo medio. Superficies pleurales normales. Grandes vasos mediastínicos y corazón sin cambios. Linfonodos hiliares y mediastínicos de tamaño normal.

Impresión:
Disminución de tamaño y densidad del los nódulos visualizados en estudio anterior.